Informe de TC de tórax

Descripción de hallazgos:
Examen técnicamente adecuado, con buena opacificación de la arteria pulmonar y sus ramas. No se observan defectos de llene en el árbol arterial pulmonar compatibles con trombos. Tronco de la arteria pulmonar de 24 mm de diámetro. Cámaras cardiacas de tamaño conservado, con relación VD/VI < 1. Calcificación del plano valvular aórtico. Grandes vasos mediastínicos de calibre normal. Ateromatosis calcificada aortocoronaria y de vasos supraaórticos. No se identifican linfonodos mediastínicos aumentados de tamaño. No se observa derrame pleural ni pericárdico. Vía aérea principal permeable. Escasas opacidades subpleurales en vidrio esmerilado, de predominio en los segmentos basales posteriores derechos, posiblemente en contexto inflamatorio-infeccioso. No se identifican focos de condensación ni nódulos pulmonares mayores de 5 mm. Cambios degenerativos intervertebrales multisegmentarios de la columna dorsal.

Impresión:
Sin evidencia de tromboembolismo pulmonar. Escasas opacidades subpleurales en vidrio esmerilado basales derechas, posiblemente en contexto inflamatorio - infeccioso. Ateromatosis calcificada aortocoronaria y de vasos supraaórticos.